Descripción de hallazgos: Árbol traqueo-bronquial principal permeable. Pulmones adecuadamente insuflados, con opacidades peribronquiales en vidrio esmerilado en lóbulo medio y lóbulo inferior izquierdo de aspecto inflamatorio. Superficies pleurales y pericardio sin alteraciones. Corazón de tamaño normal. Grandes vasos mediastínicos de trayecto y calibre normales. Ateromatosis del arco aórtico y de la aorta descendente. No se observan linfonodos mediastínicos aumentados de tamaño. Esqueleto torácico sin lesiones. Cambios post quirúrgicos y retracción en la mama izquierda.
Impresión: Opacidades peribronquiales de lóbulo inferior izquierdo y lóbulo medio de aspecto inflamatorio. Ateromatosis aórtica.